INFORME DE TC DE TÓRAX
HALLAZGOS: Árbol traqueo bronquial principal permeable. Leve engrosamiento difuso de las paredes bronquiales. Escasas bronquiectasias cilíndricas en lóbulo superior derecho y lóbulo medio. Escaso enfisema paraseptal en lóbulo superior derecho. Nódulo de 4 mm paracisural en el lóbulo medio (imagen 147), con aspecto de linfonodo intrapulmonar. No se observa nódulos sospechosos. No se observa imágenes de condensación. Superficies pleurales y pericardio sin alteraciones. Corazón de tamaño normal. Grandes vasos mediastínicos de trayecto y calibre conservado. No se observa adenopatías mediastínicas. Esqueleto torácico sin evidencias de lesiones traumáticas ni destructivas.
IMPRESIÓN: Escaso enfisema pulmonar. Algunas bronquiectasias cilindricas centrales.